Informe de TC de tórax

Hallazgos:
Tráquea y bronquios principales permeables. Pulmones hipoinsuflados. No se observan imágenes de condensación. Pequeño nódulo pulmonar sólido de 5 mm en lóbulo medio (imagen 170). No se observan otros nódulos pulmonares mayores de 4 mm. Pequeño nódulo calcificado en lóbulo inferior izquierdo de 3 mm, benigno. Superficies pleurales y pericardio sin alteraciones. Aorta torácica ascendente de calibre en valor límite normal, mide 40 mm. Restantes grandes vasos mediastínicos de calibre y trayecto conservados. Buena opacificación de la arteria pulmonar y sus ramas principales, no observando defectos de llene en el árbol arterial evaluable compatibles con trombos. El tronco de la arteria pulmonar mide 26 mm. Corazón de tamaño conservado, con relación VD/VI < 1. No se observan linfonodos mediastínicos aumentados de tamaño. Pequeños linfonodos periesofágicos de 4 mm. Esqueleto torácico sin lesiones de aspecto destructivo ni infiltrativo evidentes.

Impresión:
Pequeño nódulo pulmonar derecho, inespecífico.